Informe de TC de tórax

Hallazgos:
Vía aérea principal permeable. No se observan focos de condensación ni nódulos pulmonares mayores de 4 mm. Tenues opacidades en vidrio esmerilado pulmonares izquierdas, de distribución peribroncovascular parcheada, asociadas a alguna densidades micronodulares centrolobulillares poco definidas en el LSI. Mínimo enfisema paraseptal en lóbulos superiores. No se observa derrame pleural. Grandes vasos mediastínicos de calibre conservado. Corazón de tamaño normal. Linfonodos mediastínicos de tamaño normal. Esqueleto torácico sin lesiones destructivas. Cuerpo óseo corticado en el aspecto posterosuperior del manubrio esternal, de aspecto no agresivo.

Impresión:
Tenue vidrio esmerilado pulmonar izquierdo, que puede ser de origen inflamatorio. Sin evidencias de diseminación de enfermedad de base. Mínimo enfisema pulmonar.